Informe de TC de tórax
Hallazgos: Árbol tráqueo-bronquial principal permeable. Grandes vasos mediastínicos de trayecto y calibre normal. Pulmones bien insuflados. Extensas áreas de enfisema centrolobulillar y paraseptal bilateral con predominio en lóbulos superiores. Opacidad focal de contornos irregulares que mide 10 x 13 mm con algunas áreas de broncograma aéreo en el lóbulo superior derecho. Se observan dos opacidades focales de similares características en el segmento basal posterior del lóbulo inferior derecho y que miden 12 x 12 mm. y 11 x 13 mm respectivamente. No se observa derrame pleural. Linfonodos aumentados de tamaño subcarinales e hiliares bilaterales que miden hasta 12 mm en su eje menor. Corazón de tamaño normal.
Impresión: Enfisema centrolobulillar y paraseptal bilateral con predominio en lóbulos superiores. Opacidades focales en lóbulo superior derecho e inferior izquierdo cuya naturaleza no es posible precisar. Se sugiere control precoz. Linfonodos hiliares y mediastínicos aumentados de tamaño.